TC de tórax
Descripción de hallazgos: Tubo traqueal con su extremo distal a nivel de la carina. Bronquios principales permeables. Pulmones poco insuflados, atelectasia pasiva compresiva parcial de los segmentos basales de ambos lóbulos inferiores. Con respecto a tomografía previa se ha resuelto la condensación atelectásica en lóbulo superior derecho. Derrame pleural bilateral, de leve cuantía sin signos de encapsulamiento. Corazón de tamaño normal. Calcificación severa de arteria coronaria descendente anterior. Vía venosa subclavia izquierda con extremo en vena cava superior al igual que una vía venosa yugular derecha. Sonda enteral por esófago torácico con extremo distal a nivel abdominal. No observo áreas de consolidación, ni nódulos pulmonares sospechosos. La 7ª vértebra dorsal presenta acuñamiento anterior con aspecto de fractura flexo compresiva no reciente, sin cambios. Pequeñas opacidades centrolobulillares en ambos lóbulos superiores, inespecíficas, sin cambios.
Impresión diagnóstica: Resolución de foco en lóbulo superior derecho. Leve derrame pleural bilateral, atelectasias basales, de discreta mayor cuantía respecto a estudio previo. Ateromatosis cálcica de arterias coronarias.